TC de tórax

Hallazgos:
Vía aérea principal permeable, con engrosamiento difuso de las paredes bronquiales. Elevación del hemidiafragma izquierdo. No se observa focos de condensación. Nódulo calcificado en lóbulo superior izquierdo, benigno. Nódulo de 3 mm en el segmento superior del lóbulo inferior derecho (157). Nódulos sólidos de 5 mm y 4 mm en el segmento superior del lóbulo inferior izquierdo (imagen 124 y 127). No se observa derrame pleural. Dilatación del tronco arterial pulmonar, mide 34 mm. Aorta con calcificaciones parietales, así como en los troncos supraaórticos. Corazón de tamaño conservado, no se observa derrame pericárdico. Extensas calcificaciones en arterias coronarias. Linfonodo paratraqueal inferior derecho de 10 mm tenuemente calcificado. Ginecomastia bilateral. Acentuados cambios degenerativos en columna vertebral. No se observa lesiones óseas de aspecto agresivo.

Impresión:
Pequeños nódulos pulmonares bilaterales de naturaleza indeterminada. Dilatación de la arteria pulmonar. Ateromatosis aortocoronaria.